Informe de TC de tórax

Descripción de hallazgos:
Tráquea y bronquios principales permeables. Pequeño traqueocele posterolateral derecho, no complicado. No se identifican imágenes de condensación. Pequeños nódulos sólidos pulmonares bilaterales de hasta 4 mm en lóbulo superior derecho (imagen 86), língula (imagen 151) y segmento basal posterior del lóbulo inferior izquierdo (imagen 140 serie 4). También se observan otras opacidades nodulares bilaterales pericisurales de hasta 6 mm, algunas de morfología poligonal (imágenes 132, 141, 168, 167, 182), que pueden corresponder a linfonodos intrapulmonares. Nódulo calcificado apical derecho benigno y otros pequeños granulomas bilaterales. Grandes vasos mediastínicos de calibre y trayecto conservados. Placas ateromatosas parietales aórticas, en troncos supraaórticos y en vasos coronarios. No se observa derrame pleural ni pericárdico. Corazón de tamaño normal. Calcificaciones en el plano valvular aórtico. No se observan linfonodos mediastínicos mayores de 10 mm. Algunos linfonodos mediastínicos parcialmente calcificados. Pequeños linfonodos prevasculares de 4 mm y numerosos linfonodos axilares bilaterales, de tamaño conservado. Reservorio de quimioterapia región pectoral derecha, con catéter con extremo distal en vena cava superior. Pequeñas adenopatías retrocrurales bilaterales de hasta 6 mm. Esqueleto torácico sin lesiones agresivas evidentes. Esófago torácico dilatado y contenido líquido aéreo.

Impresión diagnóstica:
Pequeños nódulos pulmonares, de naturaleza indeterminada. Ateromatosis aortocoronaria y de vasos supraaórticos. Pequeñas adenopatías retrocrurales. Dilatación del esófago torácico.